Descripción de hallazgos: Árbol traqueo-bronquial principal permeable. Pulmones sin imágenes de condensación. Nódulos en el segmento anterior del LSD, mide 2 mm (imagen 118), en el segmento apicoposterior del LSI, mide 4 mm (imagen 82) y en el segmento superior del lóbulo inferior derecho (imagen 152). Superficies pleurales y pericardio sin alteraciones. Corazón de tamaño normal. Grandes vasos mediastínicos de trayecto y calibre normales. No se observa linfonodos mediastínicos aumentados de tamaño. Nódulo tiroideo hipodenso izquierdo de 11 mm. Esqueleto torácico sin lesiones destructivas. Pequeña hernia hiatal por deslizamiento.
Impresión: Pequeños nódulos pulmonares bilaterales de naturaleza indeterminada. Nódulo tiroideo izquierdo.